TOMOGRAFÍA COMPUTADA DE TÓRAX

HALLAZGOS:
Vía aérea principal permeable, con algunas secreciones traqueales y leve engrosamiento parietal. Pequeñas bronquiolectasias focales en el segmento anterior del lóbulo superior derecho. No se observa focos de condensación ni nódulos pulmonares sospechosos. Persisten algunas bandas parenquimatosas bibasales periféricas y leve engrosamiento septal, sin variaciones. No se observa derrame pleural. Superficie pleural sin alteraciones. Grandes vasos mediastínicos permeables y de calibre conservado. Corazón de tamaño normal, no se observa derrame pericárdico. Hernia hiatal por deslizamiento. Linfonodos mediastínicos de tamaño normal. No se observa lesiones óseas destructivas.